TC de tórax

Descripción de hallazgos:
Artefacto por movimiento respiratorio, que disminuye la calidad de imagen. Vía aérea principal permeable. Tubo traqueal con extremo distal a 29 mm de la carina. Atelectasia casi completa de los lóbulos inferiores. No se observa focos de condensación. Trazas de enfisema centrolobulillar. Derrame pleural leve a derecha y moderado a izquierda, con densidad de agua, no loculado, significativamente mayor que en examen previo. Grandes vasos mediastínicos permeables y de calibre normal. Corazón de tamaño normal, no se observa derrame pericárdico. Linfonodos mediastínicos de tamaño normal. Dos catéteres centrales derechos y uno izquierdo, todos con extremos en vena cava superior. No se observa lesiones óseas de carácter agresivo. Algunas varices en el esófago distal.